Hallazgos: La aorta mide 3,4 cm. en el anillo, 4,8 cm. en la porción sinusal, y 4,2 cm. en la unión sinotubular. El diámetro máximo de la aorta ascendente es de 5 cm. y de 3,7 cm. previo a la emergencia del tronco arterial braquiocefálico. Pequeñas calcificaciones parietales a nivel de la raíz aortica. Válvula aórtica aparentemente bicuspide (examen no gatillado, con abundantes artefactos de movimiento que no permiten evaluar con certeza las caracteristicas morofologicas de la valvula). Árbol tráqueo-bronquial principal permeable. Grandes vasos mediastínicos de trayecto y calibre normal. Pulmones bien insuflados, sin sombras de condensación ni nódulos. No se observa derrame pleural. No se observa linfonodos mediastínicos aumentados de tamaño. Importante aumento de tamaño del ventrículo izquierdo.